TOMOGRAFÍA COMPUTADA DE TÓRAX

ANTECEDENTES:
Infección retro viral. Síndrome febril.

DESCRIPCIÓN DE HALLAZGOS:
Tráquea y bronquios permeables. Leve engrosamiento bronquial bilateral. Derrame pleural bilateral leve. Atelectasia basal posterior bilateral en relación al derrame. No se observan nódulos sospechosos. Corazón aumentado de tamaño. Aorta torácica y arteria pulmonar de calibre conservado. No se observan adenopatías hiliares o mediastínicas. Linfonodos cervicales inferiores y axilares normales. Estructura ósea sin lesiones destructivas o infiltrativas.

IMPRESIÓN:
Leve derrame pleural bilateral. Atelectasia basal posterior asociado al derrame. Cardiomegalia.